Tomografía computada de tórax
Hallazgos: Examen con artefacto de movimiento, en estas condiciones. Tráquea y bronquios principales permeables. Pulmones hipoinsuflados, imágenes de condensación - atelectasia en ambos lóbulos inferiores. Persisten sin cambios significativos las opacidades nodulares pulmonares bilaterales, de predominio basal y subpleural, mayor a derecha. Superficies pleurales y pericardio sin alteraciones. Corazón aumentado de tamaño. Grandes vasos mediastínicos de trayecto y calibre normales. Ateromatosis aórtica. No se observan linfonodos mediastínicos aumentados de tamaño. Esqueleto torácico sin lesiones de aspecto agresivo.
Impresión: Focos de condensación - atelectasia en ambos lóbulos inferiores. En resto estudio no presenta variaciones significativas.